Hallazgos:
Árbol traqueo-bronquial principal permeable. Divertículo traqueal de 19 x 16 mm en relación el aspecto postero lateral derecho de la pared traqueal, sin signos de complicación actual. Nódulo de 5 mm en el lóbulo inferior derecho (175) y otro de 6 mm en lóbulo inferior izquierdo (223), sin variaciones respecto a estudio previo. Finas densidades lineales en ambas bases pulmonares que pueden corresponder a bandas atelectásicas o lesiones residuales. No se observa imágenes sugerentes de enfermedad intersticial. Algunas bronquiectasias cilíndricas en lóbulos inferiores. Han desaparecido las imágenes de impactación mucosa bronquial visibles en el examen previo. Superficies pleurales y pericardio sin alteraciones. Corazón de tamaño normal. Grandes vasos y mediastínicos de calibre normal. Calcificaciones parietales de los vasos supraaórticos, arco aórtico y aorta descendente. Como variante anatomica se observa arteria subclavia derecha aberrante de trayecto retroesofágico. No se observa linfonodos mediastínicos aumentados de tamaño.

Impresión diagnóstica:
Nódulos pulmonares, sin cambios de tamaño respecto a estudio previo. Bronquiectasas cilindricas en lobulos inferiores. Ateromatosis aórtica.